TOMOGRAFÍA COMPUTADA DE TÓRAX
ANTECEDENTES CLÍNICOS: Tumor rectal en estudio.
HALLAZGOS: Aorta, arteria pulmonar de calibre normal. Corazón de tamaño conservado. Superficies pleurales, pericardio sin alteraciones. No se demostró masas ni adenopatías mediastínicas, timo de tamaño normal para la edad. Aumento en número de ganglios axilares bilaterales no confluentes, y que alcanzan diámetros de hasta 15 mm. Tráquea y bronquios principales permeables. Pulmones adecuadamente insuflados, sin imágenes de consolidación. Nódulos calcificados en LSD de aspecto residual. No hay masas, ni nódulos pulmonares sospechosos.
IMPRESIÓN: Sin evidencia de diseminación intratorácica. Adenopatías axilares.